Tomografía computada de tórax

Hallazgos:
Vía aérea principal permeable. Han aparecido focos de condensación multifocales que comprometen principalmente el aspecto posterior y la periferia de ambos lóbulos inferiores y superiores. También se aprecian otros focos nodulares peribronquiales en vidrio esmerilado y de ubicación predominante periférica. Se asocia engrosamiento de los septos adyacentes. Nódulos sólidos de 4 mm en segmento anterior del lóbulo superior derecho y anterior del lóbulo superior izquierdo sin cambios. No se identifica derrame pleural. Corazón de tamaño normal. Calcificaciones tenues en arterias coronarias. Pericardio fino, sin derrame. Grandes vasos mediastínicos de trayecto y calibre normales. Leve ateromatosis cálcica de la aorta y de troncos supraaórticos. Pequeña adenopatía hiliar derecha de 9 mm. No se observa otros linfonodos mediastínicos aumentados de tamaño. Esqueleto torácico sin cambios.

Impresión diagnóstica:
Hallazgos altamente sospechosos de neumonía multifocal por SARS COV - 2. Resto del estudio sin cambios.